TC de tórax
Descripción de hallazgos: Se dispone de estudio previo para comparar. Examen técnicamente adecuado, con buena opacificación de la arteria pulmonar y sus ramas. No se observan defectos de línea la arteria pulmonar compatibles con trombosis. Tronco de la arteria pulmonar de calibre conservado, mide 20 mm de diámetro. Corazón de tamaño normal, sin evidencia de sobrecarga derecha. Aorta de calibre conservado. Ateromatosis calcificada aórtica y de los vasos supraaórticos. No se identifican linfonodos mediastínicos aumentados de tamaño. No se observa derrame pleural ni pericárdico. Tráquea y bronquios principales permeables. Escaso contenido mucoso en el lumen traqueal. Pulmones levemente poco insuflados. No se observan focos de condensación ni nódulos. Cambios degenerativos de la columna cervical y dorsal. Hígado de pequeño tamaño, contornos nodulares. Moderada cantidad de ascitis.
Impresión diagnóstica: Examen sin hallazgos de tromboembolismo pulmonar actual. Ateromatosis aórtica y de los vasos supraaórticos. Signos de daño hepático crónico conocidos, asociado a ascitis moderada. Resto del estudio sin cambios significativos.